Tomografía computada de tórax
Hallazgos: Tráquea y bronquios principales permeables. Artefacto de movimiento que limita evaluación del parénquima. No se observa imagen de condensación. Nódulo pulmonar sólido de 3 mm (imagen 134) en el segmento lateral del lóbulo medio. Se observa opacidades en vidrio esmerilado difuso en ambos lóbulos inferiores, más evidentes hacia posterior. También de opacidades en vidrio esmerilado hacia posterior,de distribución subpleural en lóbulos superiores. Hallazgos impresionan corresponder a fenómeno hipoventilatorio. No se observa neumotórax ni derrame pleural. Corazón de tamaño normal. Pericardio sin alteraciones. Grandes vasos mediastínicos de trayecto y calibre normal. La carótida común izquierda se origina en el tronco braquiocefálico (variante anatómica). No se observan linfonodos hiliares ni mediastínicos aumentados de tamaño. Esqueleto torácico sin lesiones. Aumento de densidad focal irregular en el tejido celular subcutáneo de la cara anterior y derecha del tórax, que impresiona corresponder a tejido mamario. Hígado de forma y tamaño normal, con densidad disminuida en forma difusa.
Impresión diagnóstica: Opacidades en vidrio esmerilado bilaterales, posiblemente debido a fenómeno hipoventilatorio. Pequeño nódulo pulmonar derecho de naturaleza determina. Esteatosis hepática.